INFORME DE TC DE TÓRAX
HALLAZGOS: Tráquea y bronquios principales permeables. Escasas imágenes de enfisema paraseptal y centrolobulillar. Discreto aumento de grosor de paredes bronquiales. Bronquiectasias cilíndricas aisladas . No se observa foco de condensación. Grandes vasos mediastínicos de trayecto y calibre normales. Placas calcificadas las paredes aórticas. Corazón de tamaño normal. Calcificaciones en arterias coronarias. Pericardio fino.
IMPRESIÓN DIAGNÓSTICA: Enfisema leve. Ateromatosis aórtica y coronaria.